Tomografía computada de tórax
Hallazgos: Vía aérea principal permeable. No se identifican focos de condensación. No se observan nódulos pulmonares sospechosos. No hay derrame ni engrosamientos pleurales. Corazón de tamaño normal. Aorta y vasos supraaórticos de calibre normal. Vena cava superior permeable. Persiste falta de representación de venas subclavia, yugular interna y braquicefálica izquierdas, concordante con secuelas de trombosis antigua. No se identifican adenopatías del mediastino. Espondilosis dorsal. Disminución difusa de la densidad ósea.
Impresión: Examen sin signos de diseminación torácica en este estudio. Restos sin variación.